TC DE TÓRAX
DESCRIPCIÓN DE HALLAZGOS: Tráquea y bronquios principales permeables. No observo nódulos pulmonares sospechosos. En el parénquima pulmonar se advierte significativa disminución de la densidad, y la extensión de las opacidades de relleno alveolar en ambos lóbulos inferiores, observándose actualmente opacidades tenues, más bien en bandas con retracción del parénquima y la superficie pleural adyacente, de aspecto residual. No observo imagen de panal de abejas. Reservorio de quimioterapia en pared torácica superior izquierda, con extremo distal de catéter en vena cava superior. Aorta, arteria pulmonar de calibre conservado. No observo adenopatías mediastínicas. No se demostró lesiones óseas sospechosas.
IMPRESIÓN DIAGNÓSTICA: Sin evidencias de diseminación neoplásica al tórax. Significativa disminución de las opacidades de relleno alveolar, sin nuevos elementos de enfermedad pulmonar difusa.